TC DE TÓRAX
DESCRIPCIÓN DE HALLAZGOS: Examen técnicamente adecuado, con buena opacificación de la arteria pulmonar y sus ramas. No se observan defectos de llene en el árbol arterial pulmonar compatibles con trombos. Tronco de la arteria pulmonar de 20 mm de diámetro. Cámaras cardiacas de tamaño conservado, con relación VD/VI < 1. Grandes vasos mediastínicos sin alteraciones. Pericardio sin alteraciones. No se observan linfonodos mediastínicos aumentados de tamaño. Árbol traquebronquial principal permeable. Ha aparecido derrame pleural leve a izquierda, asociado a atelectasia casi completa del LII, respetando parte del segmento superior. Bandas atelectásicas en base derecha en el aspecto inferior de la língula. No se observan nódulos mayores a 5 mm. Esqueleto torácico sin lesiones.
IMPRESIÓN: Examen sin evidencias de tromboembolismo pulmonar. Derrame pleural izquierdo leve asociado a atelectasia casi completa del lóbulo inferior izquierdo.